TC de tórax
Hallazgos: Examen limitado por artefactos de movimiento respiratorio. Árbol traqueo-bronquial principal permeable. Enfisema pulmonar moderado de predominio centrolobulillar y superior. Nódulo sólido paracisural derecho de 8 mm (Imagen 77), sin cambios, con aspecto de linfonodo intrapulmonar. Pequeños nodulillos pulmonares apicales bilaterales de 4 mm a derecha y 5 mm a izquierda, sin cambios. No se observa focos de condensación. Superficies pleurales y pericardio sin alteraciones. Corazón de tamaño normal. Grandes vasos mediastínicos de calibre normales. Ateromatosis aortica calcificada. Como variante anatómica la carótida izquierda nace del tronco braquiocefálico. No se observa linfonodos mediastínicos aumentados de tamaño. Esqueleto torácico sin lesiones traumáticas ni infiltrativas evidentes.
Impresión: Pequeños nódulos pulmonares sin cambios. Moderado enfisema pulmonar. Ateromatosis aortica calcificada.